Tomografía computada de tórax
Antecedentes: Se cuenta con radiografía de junio de 2017.
Hallazgos: Vía aérea principal permeable. Marcado engrosamiento difuso de las paredes bronquiales, especialmente en los lóbulos superiores. Leve disminución de volumen del lóbulo superior derecho, de aspecto secuelar. Foco de condensación periférico en el segmento anterior del lóbulo superior derecho y focos de relleno alveolar y vidrio esmerilado peribroncovasculares en los segmentos apical y posterior del mismo lóbulo. También se observa áreas de relleno alveolar en la periferia del lóbulo superior izquierdo y del lóbulo inferior derecho. Varios de estos focos estaban presentes en radiografía previa. Algunas imágenes en vidrio esmerilado peribronquiolares mal definidas en los lóbulos superiores. No se observa derrame pleural. Superficie pleural lisa. Grandes vasos mediastínicos de calibre normal, con calcificaciones parietales aórticas. Corazón de tamaño normal, sin derrame pericárdico. Calcificaciones en arterias coronarias. Linfonodos hiliares bilaterales calcificados, de tamaño normal. No se observa adenopatías mediastínicas. Esqueleto torácico sin lesiones destructivas.
Impresión: Neumonía multifocal, de predominio en lóbulos superiores. El tiempo de evolución prolongado plantea diagnósticos diferenciales como neumonía eosinófila y vasculitis. Ateromatosis aortocoronaria.